Informe de TC de tórax
Hallazgos: Traqueostomía anterior a nivel torácico T1- T2, con extremo distal en tercio proximal de traquea. No se observa cuff inflado. Escasa cantidad de secreciones supra e infraglóticas. Moderada cantidad de secreciones en tráquea distal y bronquio fuente izquierdo. Focos de condensaciones en ambos lóbulos inferiores asociado a numerosas opacidades centrolobulillares. Derrame pleural laminar bilateral. Grandes vasos mediastínicos de calibre y trayecto conservado. Corazón de tamaño normal. No se observa linfoadenopatías mayores de 10 mm. En la región cervical posterior, posterior a la traquea, se observa una región con aumento de la densidad de partes blandas, asociados a algunas burbujas de gas y material hemostático, sin una clara colección. Drenaje cervical izquierdo con extremo lateral al lóbulo tiroideo izquierdo. Aumento de volumen de los planos subcutáneos y muscular cervical izquierdos.
Impresión: Focos de condensación de ambos segmentos basales posteriores, que por sus morfología y ubicación sugieren una etiología macroaspirativa. Cambios postquirúrgicos de la región cervical izquierda y retrotraqueal. Traqueostomía con extremo distal en la tráquea.